Hallazgos:
Persiste el neumomediastino, siendo de menor cuantía en este examen, disecando región pre y perivascular y en menor medida peribronquial, con permanencia de enfisema subcutáneo de partes blandas de la pared torácica y cuello. No se observan signos de neumotórax. Tráquea y bronquios principales permeables. Pulmones bien insuflados, sin evidencias de enfisema intersticial, han disminuido las opacidades difusas en vidrio esmerilado, identificándose en la actualidad engrosamientos septales y lineas irregulares de predominio en lóbulos inferiores, con respeto del área subpleural. No se identifican áreas quísticas. No se observan linfonodos mediastínicos aumentados de tamaño. Corazón de tamaño normal. Como hallazgo incidental se identifican dos cálculos renales izquierdos, de hasta 4 mm, sin signos de hidronefrosis.

Impresión diagnóstica:
En comparación con examen previo, ha disminuido el neumomediastino, persistiendo el enfisema subcutáneo de partes blandas del tórax y cuello. Las alteraciones descritas en relación al parénquima pulmonar son sugerentes de infección por p. jiroveci